TC de tórax
Hallazgos: Árbol tráqueo-bronquial principal permeable. Grandes vasos mediastínicos de trayecto y calibre normal. Colección liquida hiperdensa peri aorta ascendente sin variaciones. Neumotórax derecho laminar. Ya no es visible enfisema subcutáneo ni signos de neumomediastino. Extenso enfisema centrolobulillar y paraseptal, con bulas apicales mayores a derecha de hasta 5 cms. Han diminuido las condensaciones basales bilaterales. Persiste condensación basal posterior del LID, de menor tamaño que en examen previo. Bandas atelectásicas basales izquierdas. No se observa derrame pleural. No se observa linfonodos mediastínicos aumentados de tamaño. Sonda enteral avanzada a abdomen. Asas de alambre de estereotomía continuas. Clips quirúrgicos en línea media. Esternotomia no consolidada, no desplazada. Corazón aumentado de tamaño. Válvula protésica aórtica y recambio aorta ascendente. Leve derrame pericárdico. No se observa linfonodos mediastínicos aumentados de tamaño.
Impresión: Enfisema buloso. Neumotorax derecho laminar. Condensación subsegmentaria basal derecha. Bandas atelectásicas basales izquierdas. Leve derrame pericárdico. Colección peri aorta ascendente sin cambios.